TC de tórax
Hallazgos: Árbol tráqueo-bronquial principal permeable. Grandes vasos mediastínicos de trayecto y calibre normal. Pulmones bien insuflados, con áreas parchadas de vidrio esmerilado y retículo intralobulillar en ambos pulmones, de distribución central y periférica. Estas zonas alteradas se asocian en su mayoría a bronquiolectasias por tracción, lo que sugiere fibrosis. No se observa derrame pleural. Linfonodos mediastínicos, el de mayor tamaño mide 1cm en su diámetro menor con área hipodensa central ubicado en región paratraqueal derecha. Corazón de tamaño normal. Columna dorsal sin hallazgos patológicos